INFORME DE TC DE TÓRAX

HALLAZGOS:
Árbol traqueo-bronquial principal permeable. Nódulo mixto de 8 mm en el segmento superior del lóbulo inferior izquierdo, con componente solido de 4 mm (imagen 92). Opacidad en vidrio esmerilado de 6 mm ubicado en el segmento basal posterior del lóbulo inferior izquierdo (imagen 189). En el vértice del hemitórax izquierdo se observa imágenes sugerentes de bulas. Superficies pleurales y pericardio sin alteraciones. Corazón de tamaño normal. Ateromatosis cálcica coronaria. Grandes vasos mediastínicos de trayecto y calibre normales. Ateromatosis cálcica aórtica y de vasos supraaórticos. No se observan linfonodos mediastínicos aumentados de tamaño. No se visualizan lesiones óseas infiltrativas. Hemangioma del cuerpo vertebral T8. Nódulo sólido hiperdenso de 7 mm ubicado en el plano cutáneo de la región torácica posterior izquierda.

IMPRESIÓN DIAGNÓSTICA:
Nódulo mixto y opacidad en vidrio esmerilado izquierdos, indeterminados. Se sugiere controlar. Ateromatosis aortocoronaria y de vasos supraaórticos. Bulas apicales en pulmón izquierdo (visibles en radiografia de columna total de febrero 2017).